Informe de TC de tórax
Descripción de hallazgos: Árbol traqueobronquial principal permeable. 7 Pequeños nódulos pulmonares bilaterales en seguimiento, sin cambios desde estudio previo. (imágenes 170, 175, 189, 190, 222 y 231). Se observan nódulos menores de 3mm en lóbulo inferior izquierdo que no presentan cambios. (Imágenes 126, 179, 193, 208) No se identifica derrame pleural ni pericárdico. Corazón de tamaño normal. Grandes vasos mediastínicos de trayecto y calibre conservado. Linfonodos mediastínicos de tamaño normal. Timo sin lesiones. Sin lesiones de carácter destructivo en esqueleto torácico.
Impresión: Pequeños nódulos pulmonares estables.